Informe de TC de tórax
Hallazgos: Vía aérea principal permeable. Pulmones adecuadamente insuflados. No se observan imágenes de condensación ni nódulos pulmonares sospechosos. Bula subpleural en lóbulo medio, de discreto mayor tamaño que en estudio previo, actualmente mide 34 mm. Grandes vasos mediastínicos de calibre conservado. Corazón de tamaño normal. No se observan linfonodos mediastínicos aumentadas de tamaño normal. No se observan lesiones óseas destructivas en el esqueleto torácico.
Impresión: Bula en lóbulo medio.